DESCRIPCIÓN DE HALLAZGOS: Examen técnicamente adecuado, con buena opacificación de la arteria pulmonar y sus ramas. Defecto de llene parcial en rama subsegmentaria para el segmento posterior de la língula. Aumento de calibre del tronco de la arteria pulmonar, mide 31 mmde diámetro. Aorta elongada, con adecuado diámetro. Ateromatosis aórtica. Cámaras cardiacas aumentadas de tamaño, con relación VD/VI < 1. Árbol traqueo-bronquial principal permeable. Foco de relleno alveolar en el segmento apical del lóbulo superior derecho, con algunos contornos conexos.Hay leve aumento de la atenuación en el parénquima pulmonar adyacente. Atelectasia de ambos lóbulos inferiores, siendo prácticamente completa a izquierda. Leve derrame pleural bilateral. Adenopatías mediastínicas pre y paratraqueales de hasta 12 mm en su eje menor. Esqueleto torácico sin lesiones traumáticas ni infiltrativas evidentes. Cambios degenerativos de la columna dorsal.
IMPRESIÓN: Hallazgos compatibles con tromboembolismo pulmonar izquierdo, subsegmentario, sin signos de sobrecarga ventricular. Foco de relleno alveolar en el segmento apical del lóbulo superior derecho, que puede estar en contexto de cuadro inflamatorio infeccioso. Otra posibilidad es una lesión expansiva.Se sugiere controlar. Atelectasia de ambos lóbulos inferiores. Leve derrame pleural bilateral. Adenopatías mediastínicas, inespecíficas. Aumento de calibre del tronco de la arteria pulmonar. Cardiomegalia. Ateromatosis aórtica.